INFORME DE TC DE TÓRAX

HALLAZGOS:
Se ha retiradoel tubo pleurostomía izquierdo. Aumento leve del derrame pleural ipsilateral loculado, el que presenta áreas de mayor densidad en fase sin contraste y burbujas aéreas. No se identifica signos de sangrado activo arterial o venoso. Aparición de condensación - atelectasia en el segmento apicoposterior del lóbulo superior izquierdo y leve aumento de tamaño de la condensación-atelectasica lingular. Ha aparecido área de vidrio esmerilado periférico en el lóbulo superior izquierdo. Estabilidad de la condensación cavitada del lóbulo superior derecho, del lóbulo medio y del segmento basal anteromedial del LII. Aparición de moderado neumotórax izquierdo y leve aumento del neumotórax loculado derecho. Estabilidad de las opacidades nodulares peribroncovasculares en el segmento superior del lóbulo inferior derecho en el segmento anterior del LSI. Moderado de enfisema centroacinar. Extenso enfisema de las partes blandas de la pared del hemitórax izquierdo con extensión a la región supraclavicular, dorsal y cervical baja. Leve cantidad de enfisema bajo el pectoral mayor derecho. Adenopatías mediastínicas e hiliares bilaterales sin cambios significativos. Corazón, grandes vasos mediastínicos y esqueleto torácico sin cambios.

IMPRESIÓN:
Derrame pleural izquierdo complicado, con contenido hemático, sin signos de sangrado activo. Aparición de focos de condensación-atelectasia en el lóbulo superior izquierdo y aumento de tamaño de la condensación-atelectasia lingular. Estabilidad del resto de los focos de condensación cavitados. Área vidrio esmerilado en el lóbulo superior izquierdo, puede corresponder a foco de hemorragia alveolar. Moderado neumotórax bilateral. Extenso enfisema de las partes blandas del hemitórax izquierdo y regiones contiguas. Restos sin cambios significativos.